Hallazgos: Vía aérea principal permeable, con algunas secreciones finas en la tráquea. El compromiso pulmonar bilateral no ha variado en extensión, compromete todos los lóbulos, principalmente los lóbulos inferiores, queestán disminuidos de volumen. Sin embargo, se han resuelto los focos de condensación y ahora se observa vidrio esmerilado, engrosamiento septal y opacidades reticulares, que se asocian bronquiectasias y bronquiolectasias por tracción. No han aparecido nódulos de carácter sospechoso. Pequeño quiste aéreo del lóbulo superior derecho, leve mayor tamaño, inespecífico. No se observa derrame pleural. Grandes vasos mediastínicos con dilatación del tronco arteria pulmonar hasta 34 mm y calcificaciones parietales aórticas y en troncos supraaórticos. Corazón de tamaño normal, no se observa derrame pericárdico. Calcificaciones coronarias. Hernia hiatal por deslizamiento. No se observan adenopatías. Sin lesiones óseas de carácter agresivo.
Impresión diagnóstica: Los hallazgos pulmonares descritos son concordantes con la evolución de una neumonía viral por covid 19 a fibrosis pulmonar. Ateromatosis aortocoronaria. Hernia hiatal. Dilatación de la arteria pulmonar.